TC DE TÓRAX
DESCRIPCIÓN DE HALLAZGOS: Tráquea y bronquios centrales permeables. Nódulo de 9 mm en la región central del segmento anterior del lóbulo superior izquierdo. Otros nódulos de 2 a 3 mm en este mismo segmento y el posterior del lóbulo superior derecho. Adenopatías de 10 mm cada una en la región paratraqueal inferior izquierda y aorto pulmonar. Corazón y vasos mediastínicos de calibre y trayecto normal. No hay derrame pleural ni pericárdico.
IMPRESIÓN: Nódulos pulmonares. Adenopatias mediastínicas.